TOMOGRAFÍA COMPUTADA DE TÓRAX

DESCRIPCIÓN DE HALLAZGOS:
Árbol traqueo-bronquial principal permeable. Pulmones adecuadamente insuflados, sin imágenes de condensación ni nódulos sospechosos. Superficies pleurales y pericardio sin alteraciones. Corazón de tamaño normal. Origen aórtico de arteria vertebral izquierda, como variante anatómica. Grandes vasos mediastínicos de trayecto y calibre normales. Adenopatías en regiones cervical inferior y supraclavicular izquierdas, la mayor de ellas mide 23 mm; subcarinal de 13 mm e hiliares bilaterales de hasta 14 mm a derecha. Linfonodos subaórtico de 8 mm y paratraqueal derecho de 9 mm. Espondilosis dorsal. Resto de esqueleto torácico sin lesiones.

IMPRESIÓN:
Adenopatías cervicales inferiores y supraclaviculares izquierdas e hiliares bilaterales, que puede estar en contexto de síndrome linfoproliferativo.